Tomografía computada de tórax

Hallazgos:
Árbol traqueo-bronquial principal permeable. No se observa focos de condensación ni nódulos sospechosos. Pequeño nódulo calcificado de 2 mm en segmento basal posterior del lóbulo inferior izquierdo, benigno. Superficies pleurales y pericardio sin alteraciones. Corazón de tamaño normal. Grandes vasos mediastínicos de trayecto y calibre normales. Imagen lineal hiperdensa de aproximadamente 20 mm en relación a las cámaras cardíacas derechas, inespecífica, pudiera corresponder a calcificación o a fragmento de catéter. No se observa linfonodos mediastínicos aumentados de tamaño. Esqueleto torácico sin lesiones traumáticas ni destructivas. Masa heterogénea con calcificaciones en el riñón izquierdo, parcialmente delimitada e este estudio no contrastado. Nódulo sólido de 20 mm, 27 UH, en la glándula suprarrenal izquierda.

Impresión:
Sin evidencia de diseminación secundaria torácica. Masa renal izquierda, concordante con diagnóstico de referencia. Nódulo suprarrenal izquierdo, que puede ser de origen secundario.